TC de tórax
Descripción de hallazgos: Árbol tráqueo-bronquial principal permeable. Grandes vasos mediastínicos de trayecto y calibre normal. Aorta con calcificaciones parietales. Pulmones bien insuflados, sin imágenes de condensación ni nódulos. Persiste sin cambios nódulo de 3 mm en el segmento anteromedial del lóbulo inferior izquierdo. No se observa derrame pleural. Linfonodos mediastínicos de tamaño normal. Corazón sin variaciones. No se observan lesiones óseas sospechosas.
Impresión: Nódulo sólido en LII de naturaleza indeterminada, sin cambios respecto a examen previo. Ateromatosis aórtica.